Informe de TC de tórax
Hallazgos: Adecuado contraste de la arteria pulmonar y sus ramas principales. Pequeño defecto de llene periférico en la rama arterial para el segmento basal anteromedial izquierdo, sugerente de trombo. Atelectasia lineal en el parénquima pulmonar distal. El tronco de la arteria pulmonar es de calibre normal, mide aproximadamente 27 mm. Corazón aumentado de tamaño, con una relación ventrículo derecho / ventrículo izquierdo menor a 1. Grandes vasos mediastínicos de calibre y trayecto normales, con placas de ateromas calcificadas en la aorta, troncos supra aórticos y arterias coronarias. Calcificaciones en el plano valvular mitral. No se observa linfonodos mediastínicos aumentados de tamaño. Tráquea y árbol bronquial permeables. No se observa focos de consolidación. Nódulos bilaterales calcificados, el mayor de 4 mm en segmento basal posterior derecho, benignos. No se identifica derrame pleural ni neumatórax. Hernia hiatal por deslizamiento con fondo y parte del cuerpo gástrico en el mediastino posterior. Área de enfisema centro lobulillar aislada de 7 mm en el segmento lingular inferior. Nódulo hipodenso parcialmente calcificados de 9 mm en el lóbulo tiroideo derecho.
Impresión diagnóstica: Tromboembolismo pulmonar del segmento basal anteromedial izquierdo, sin signos de sobrecarga ventricular. Ateromatosis cálcica de aorta, tronco supra aórtico y arterias coronarias. Cardiomegalia. Calcificación de la válvula mitral. Hernia hiatal por deslizamiento. Nódulo tiroideo derecho.